TOMOGRAFÍA COMPUTADA DE TÓRAX

HALLAZGOS:
Vía aérea principal permeable. No se observa imágenes de condensación. Persisten densidades nodulares centrolobulillares con distribución en árbol en brote en lóbulo superior derecho, y en menor medida en el lóbulo medio, sin variaciones significativas. Algunos nódulos pulmonares bilaterales de hasta 5 mm sin cambios. No se observa derrame pleural ni neumotórax. Grandes vasos mediastínicos permeables y de calibre conservado, con extensas placas de ateroma parietales aórticas calcificadas y en troncos supraaórticos. Corazón levemente aumentado de tamaño. Linfonodos paraaórticos derechos y retrocrurales de hasta 8 mm. Reservorio de quimioterapia en pared torácica derecha con catéter con extremo insinuado en vena cava superior. Dispositivo de marcapaso con electrodos con extremos en aurícula y ventrículo derechos. Extensas calcificaciones en arterias coronarias.

IMPRESIÓN:
Pequeños nódulos pulmonares bilaterales de naturaleza indeterminada sin cambios. Densidades centrolobulillares pulmonares derechas sin variaciones, que pueden estar en contexto de compromiso inflamatorio o impactación mucosa de la vía aérea pequeña. Cardiomegalia leve. Linfonodos paraesofágicos y retrocrurales levemente aumentados de tamaño. Ateromatosis cálcica aórtica, de arterias coronarias y tronco supraaórticos.